TC de tórax
Hallazgos: Artefacto por movimiento cardíaco, adecuado contraste arteria pulmonar y sus ramas, no se observaron defectos de llenado compatibles con trombos. El tronco de la arteria pulmonar mide 31 mm. Corazón de tamaño normal, no se observa derrame pericárdico. Aorta torácica permeable y de calibre normal. No se identifica derrame pleural ni adenopatías. Vía aérea principal permeable. Focos de condensación bilaterales de distribución periférica en los lóbulos inferiores, lóbulo medio y língula, acompañados de imágenes en vidrio esmerilado periféricas en los lóbulos superiores y opacidades en banda subpleurales. No se observan lesiones óseas de carácter agresivo.
Impresión: Sin evidencias de tromboembolismo pulmonar. Neumonía multifocal con patrón altamente sugerente de Covid 19. Leve dilatación de la arteria pulmonar.